Tomografía computada de tórax
Hallazgos: Árbol traqueo-bronquial principal permeable, con algunas secreciones en tráquea superior. Significativa mayor extensión de las opacidades en vidrio esmerilado, actualmente alcanzando un 60-70% aproximadamente del volumen pulmonar total. Focos de condensación también presentan mayor extensión, agregándose algunos peribroncovasulares. Persisten áreas engrosamiento septal en patrón de empedrado. Enfisema centroacinar leve. Quistes aéreos de hasta 16 mm sin cambios. Se ha agregado derrame pleural bilateral de leve cuantía. Corazón de tamaño normal. Leve derrame pericárdico, de discreta menor cuantía. Aorta dilatada en su porción ascendente y elongada en su porción descendente, sin cambios. Ateromatosis aortocoronaria. Vena cava superior de calibre normal. Adenopatías paratraqueales inferiores de similar tamaño. No se han agregado lesiones de aspecto agresivo.
Impresión: Significativa progresión del compromiso parenquimatoso pulmonar, con mayor extensión y condensación de los focos neumónicos. Se ha agregado derrame pleural bilateral leve. Persiste leve derrame pericárdico, de discreta menor cuantía. Resto sin cambios significativos.